TC de tórax
Hallazgos: Árbol traqueobronquial principal permeable, con fenómenos de impactación mucosa en LII, lóbulo medio y língula. Nódulos pulmonares descritos en examen previo, no presentan cambios en cuanto a tamaño y tampoco se observa nuevos nódulos. El de mayor tamaño es de 5 mm (imagen 40) en ápice del LSD. Enfisema centrolobulillar y paraseptal leve. Las impactaciones mucosas de lóbulo medio y língula se asocian a bandas parenquimatosas, signos de disminución de volumen y algunos pequeños nódulos centrolobulillares. Aneurisma sacular del ligamento arterioso, sin evidencia de ductus permeable. Pleura sin alteraciones. Corazón de tamaño normal, pericardio sin alteraciones. Grandes vasos mediastínicos de calibre y trayecto conservados. Algunas calcificaciones parietales aórticas. No se observa linfonodos mediastínicos aumentados de tamaño. Espondilosis dorsal leve. No se observa lesiones óseas infiltrativas. Reservorio de quimioterapia pectoral derecho, con catéter yugular con extremo distal en vena cava superior. Clips quirúrgicos en esófago distal.
Impresión: Nódulos pulmonares bilaterales que no han presentado cambios respecto a estudio previo. Enfisema pulmonar leve. Algunos signos inflamatorios de la vía aérea pequeña en língula y lóbulo medio.